Informe de TC de tórax

Descripción de hallazgos:
La aorta ascendente es de calibre normal, sin engrosamiento parietal, alcanza un calibre de 2,3 cm. No se observa alteración del calibre ni engrosamiento parietal del arco ni de los troncos supraaórticos. A nivel de la aorta descendente proximal se inicia un engrosamiento de la pared de la aorta, que se extiende hasta la unión toraco-abdominal, y que no presenta variación con el estudio precedente. Se asocia a una dilatación del tercio medio de la aorta descendente, que alcanza un diámetro máximo de 3 cm, sin variación con respecto al control previo. En el tercio distal de la aorta torácica descendente se ve una disminución de calibre, que alcanza un calibre mínimo de 1,5 cm lo que tampoco ha variado. No se observo derrame pleural ni pericárdico. Corazón de tamaño normal. El tronco de la arteria pulmonar mide 2,4 cm, y se ve adecuada permeabilidad de las ramas principales y segmentarias.

Impresión diagnóstica:
Control de enfermedad de Takayasu, con aneurisma del tercio medio de la aorta descendentey leve estenosis de su tercio distal, sin variaciones significativas al comparar con examen previo. Se sugiere mantener control imagenológico con Angio-RM.